Tomografía computada de tórax
Hallazgos: Árbol traqueo-bronquial principal permeable. No se observa focos de condensación ni nódulos sospechosos. Mínimo enfisema paraseptal pulmonar. Atelectasias lineales bibasales. Superficies pleurales y pericardio sin alteraciones. Corazón de tamaño normal. Grandes vasos mediastínicos de trayecto y calibre normales. Linfonodo paracardíaco derecho de 8 mm, adyacente a la vena cava inferior. Esqueleto torácico sin lesiones traumáticas destructivas.
Impresión: Mínimo enfisema pulmonar. Pequeña adenopatía paracardíaca derecha.